Informe de TC de tórax

Hallazgos:
Aorta torácica adecuadamente opacificada, es de calibre conservado, con algunas placas de ateroma calcificada a que no generan estenosis significativa. Arteria pulmonar de calibre conservado y sus principales ramas se observan permeables. Vasos supraaórticos de configuración y calibre normal. Tráquea y bronquios principales de calibre conservado, permeables. Se ovserva varios nodulos pulmonares, todos menores de 4 mm, de aspecto inespecífico. No se observa imágenes sugerentes de condensaciones. No se observa derrame pleural. Corazón de tamaño normal. No se observa derrame pericárdico.

Impresión diagnóstica:
Ateromatosis de aorta torácica y abdominal de leve cuantía, sin estenosis significativas. Nódulos pulmonares bilaterales de aspecto inespecífico.